Informe de TC de tórax

Hallazgos:
Traquea y bronquios permeables, de calibre normal. Secreciones traqueales. Opacidades hipoventilatorias basales posteriores bilaterales. No se observan nódulos ni focos de condensación. Grandes vasos de trayecto y calibre conservado. Arterioesclerosis aórtica. Corazón de tamaño normal. Pericardio sin alteraciones. Linfonodos hiliares y mediastínicos de tamaño normal.

Impresión:
Examen sin hallazgos sugerentes de diseminación secundaria en el tórax.